INFORME DE TC DE TÓRAX
HALLAZGOS: Árbol tráqueo-bronquial principal permeable. Grandes vasos mediastínicos de trayecto y calibre normal. Se ha hecho evidente un nódulo pulmonar de aproximadamente 2,5 mm de diámetro en el segmento anterior del lobulo superior derecho, que en control previo media solo 1 mm. En este mismo segmento ha aparecido un pequeño nódulo de 3 mm. Los restantes nódulos pulmonares (todos menores de 5 mm) no presentan variaciones. No se observa derrame pleural. No se observa linfonodos mediastínicos aumentados de tamaño. Corazón de tamaño normal.
IMPRESIÓN: Pequeños nódulos pulmonares menores de 1 cm de diámetro, la mayoría estables en tamaño y uno con discreto aumento de tamaño. Pequeño nódulo pulmonar de reciente aparición.